Informe de TC de tórax
Hallazgos: Vía aérea principal permeable. No se observa condensaciones. Nódulo poligonal de 6 mm en el segmento apical del lóbulo superior derecho, imagen 44, sin cambios. Nódulo de 6 mm en el segmento basal lateral del lóbulo inferior izquierdo (imagen 213). Pequeño engrosamiento septal liso de predominio en ambas bases, sin cambios. Enfisema centrolobulillar y paraseptal leve. Leve neumotórax apical izquierdo. Leve derrame pleural izquierdo, de menor cuantía respecto a examen previo, con catéter multipropósito con extremo distal en región postero-basal del espacio pleural. Corazón de tamaño normal. Calcificaciones coronarias. Pericardio sin alteraciones. Aorta torácica y tronco de la arteria pulmonar de trayecto y calibre normales. Placas ateromatosas parcialmente calcificadas aórticas y en troncos supraaórticos. Linfonodo paratraqueal superior derecho, de 10 mm, sin cambios. Linfonodos hiliares derechos de hasta 7 mm. Esqueleto torácico sin lesiones traumáticas ni destructivas evidentes. Espondilosis dorsal. Cálculo calcificado en el lumen vesicular.
Impresión diagnóstica: Significativa disminución del derrame pleural izquierdo. Leve neumotórax izquierdo. Enfisema pulmonar leve. Linfonodo paratraqueal superior derecho, sin cambios. Pequeños nódulos pulmonares de naturaleza indeterminada. Ateromatosis aórtica, coronaria y de troncos supraaórticos. Colelitiasis.